Informe de TC de tórax

Hallazgos:
Examen técnicamente adecuado, con buena opacificación de la arteria pulmonar y sus ramas. No se observan defectos de llene en la arteria pulmonar compatibles con trombos. Tronco de la arteria pulmonar de 21 mm de diámetro. Cámaras cardíacas de tamaño conservado, con relación VD/VI menor a 1. Grandes vasos mediastínicos sin alteraciones. No se observa linfonodos mediastínicos aumentados de tamaño. Ha disminuido significativamente el derrame pleural izquierdo, siendo actualmente laminar. Persiste la disminución de volumen y algunas opacidades atelectásicas subsegmentarias del lóbulo inferior izquierdo y língula. No se identifica neumotórax. Pericardio sin alteraciones. Árbol traqueo-bronquial principal permeable. No han aparecido focos de condensación ni nódulos pulmonares de aspecto sospechoso. Esqueleto torácico sin lesiones de aspecto agresivo. Lesión hipodensa en el segmento II hepático, de aspecto quístico, sin cambios. Nódulo en el espesor de la cúpula diafragmática izquierda, con densidad de tejido adiposo, probablemente de estirpe lipomatosa, sin variación.

Impresión:
Examen sin evidencia de tromboembolismo pulmonar. Disminución significativa del derrame pleural izquierdo, actualmente laminar. Atelectasias subsegmentarias del LII y língula, residuales. Resto del estudio sin cambios significativos.